Hallazgos:
Examen técnicamente adecuado, con escasa opacificación de las ramas para el LID. No se observan evidentes defectos de llene que sugieran trombos. Tronco de la arteria pulmonar de 24 mm de diámetro. Cámaras cardiacas de tamaño conservado, con relación VD/VI < 1. Sin derrame pericárdico. Grandes vasos mediastínicos sin alteraciones. No se observan linfonodos mediastínicos aumentados de tamaño. Árbol traqueo-bronquial principal permeable. Opacidad en vidrio esmerilado difuso en segmento posterior del LSD, superior del LID y basales posteriores del LII. Atelectasia-condensación de los segmentos basales del LID. Atelectasias subsegmentarias basales izquierdas. Derrame pleural bilateral, moderado a derecha y leva a izquierda. Esqueleto torácico sin lesiones.

Impresión:
Sin evidentes hallazgos de TEP. Derrame pleural bilateral moderado a derecha y leve a izquierda. Atelectasia y condensación basal derecha. Opacidades en vidrio esmerilado basales inespecíficas.